TC de tórax

Hallazgos:
Tubo traqueal bien situado. Persiste extensa condensación en el lóbulo superior derecho, que se ha cavitado. Los focos de condensación de los lóbulos inferiores han aumentado y se asocian a atelectasia parcial. No se observa derrame pleural de cuantía importante. Los tubos de drenaje pleural no han cambiado de posición. No se observa neumotórax. Corazón y grandes vasos sin cambios. Persiste la imagen de una colección mediastínica adyacente a la aorta y la arteria pulmonar a derecha, sin variaciones significativas. No hay signos de dehiscencia de suturas.